Hallazgos:
El proceso inflamatorio subpectoral derecho se ha resuelto, solo persiste pequeña imagen líquida de 15 mm en la región axilar. Los vasos venosos subclavios y yugulares internos se observa permeables. Pequeñas imágenes densas lineales en la vena yugular interna y vena cava superior, probablemente fragmentos de catéter o calcificaciones. Vía venosa subclavia izquierda con extremo distal en la vena ácigos. Corazón aumentado de tamaño. Stent en la arteria coronaria DA. Calcificación leve de la aorta torácica. Sonda enteral por esófago torácico con extremo distal a nivel gástrico. No hay adenopatías mediastínicas. Tubo traqueal bien posicionado. Bronquios principales permeables. Pulmones poco insuflados con atelectasia subsegmentaria de ambos lóbulos inferiores. No observo derrame pleural. El pericardio es fino y no presenta derrame.

Impresión:
Catéter venoso izquierdo con su extremo distal en la vena ácigos. Ateromatosis aortocoronaria. Resolución del proceso inflamatorio subpectoral derecho.